Hallazgos:
Árbol tráqueo-bronquial principal permeable. Grandes vasos mediastínicos de trayecto y calibre normal. No se observan imágenes de condensación. No se observan nódulos pulmonares sospechosos. No se observa derrame pleural. No se observa linfonodos mediastínicos aumentados de tamaño en rango patológico. Corazón de tamaño normal.

Impresión:
Examen sin evidencias actuales de diseminación intratorácica.